Tomografía computada de tórax
Hallazgos: Árbol tráqueo-bronquial principal permeable. Grandes vasos mediastínicos de trayecto y calibre normal. Pulmones bien insuflados, múltiples nódulos bilaterales, que miden hasta 7 mm, que impresionan como implantes secundarios. Leve derrame pleural bilateral. Linfonodos mediastínicos mayores a 10 mm, que predominan en ventana aorto-pulmonar e hilio izquierdo. Adenopatías en grasa epipericárdica. Corazón de tamaño normal.
Impresión: Ca de colon etapa IV, con múltiples nódulos bilaterales que impresionan como implantes secundarios. Adenopatías mediastínicas y en grasa epipericárdica. Leve derrame pleural bilateral.